TC de tórax
Descripción de hallazgos: Árbol traqueo bronquial principal permeable. Nodulos cavitados de 5 mm de diametro en el segmento basal lateral de ambos lobulos inferiores. Nódulo sólido de 3 mm de diámetro en el segmento basal antero medial del lóbulo inferior izquierdo. Nódulo calcificado de aspecto benigno en el segmento ápico posterior del lóbulo superior izquierdo. Masa sólida en el tercio medio del esófago, que oblitera casi por completo el lumen. Dilatación de esófago hacia proximal. Linfonodo paratraqueal superior derecho de 6 mm de diámetro en el eje menor. Linfonodo paratraqueal superior izquiedo de 10 mm de diámetro en el eje menor. Linfonodos patraqueales inferiores y precarinales, de aproximadamente 10 mm de diámetro en el eje menor. Linfonodos subcarinales, también de aproximadamente 10 mm de diámetro en el eje menor. Cámaras cardíacas de tamaño normal. Calcificaciones en arterias coronarias Estructuras vasculares mediastínicas sin alteraciones salvo algunas placas calcificadas en las paredes aórticas.
Impresión: Ca esofágico diagnosticado. Pequeños nódulos cavitados en ambos lóbulos inferiores posiblemente lesiones metastásicas. Linfonodos mediastínicos y paratraqueales superiores e inferiores derechos. No es posible precisar si corresponden a metástasis. Ateromatosis calcica aortica y coronaria.